TOMOGRAFÍA COMPUTADA DE TÓRAX

DESCRIPCIÓN DE HALLAZGOS:
Tráquea y bronquios principales permeables. No se observan focos de condensación ni nódulos pulmonares sospechosos. Derrame pleural bilateral leve no loculado asociado a atelectasias pasivas subsegmentarias basales posteriores bilaterales. En este estudio no gatillado se observa dilatación de los senos de Valsalva con diámetro máximo de 52 mm. La unión sinotubular, mide 42 mm y la región tubular 38 mm Cambios quirúrgicos en el tracto de salida del VD y región perimembranosa. No observo evidentes imágenes nodulares en la válvula aórtica o pulmonar. Catéter venoso yugular derecho con extremo distal en vena cava superior. Corazón aumentado de tamaño, principalmente el VI. Linfonodos prevasculares de hasta 9 mm. No se observa linfonodos mediastínicos o hiliares mayores a 10 mm. Nódulo hipodenso tiroideo izquierdo de 8 mm. Estructura ósea sin lesiones de aspecto agresivo. Alambres de esternotomía bien alineados, con discontinuidad de la quinta y sexta asa.

IMPRESIÓN:
Cambios quirúrgicos de cardiopatía congénita operada. Cardiomegalia. Dilatación de la raíz aórtica. Derrame pleural bilateral leve, con atelectasias pasivas subsegmentarias.